Informe de TC de tórax
Hallazgos: Árbol traqueo bronquial principal permeable. Estructuras vasculares y mediastínicas de trayecto y calibre normal. No se observan linfonodos mediastínicos aumentados de tamaño. Cámaras cardiacas de tamaño normal. Nódulo calcificado de 2 mm en el segmento ápico posterior del lóbulo superior izquierdo y otro en el segmento basal lateral del lóbulo inferior izquierdo de 3 mm . Nódulo de 2 mm de en el segmento ápico posterior del lóbulo superior izquierdo. Nódulo paracisural de 3,5 mm en el segmento superior del lóbulo inferior izquierdo. Nódulo de 2 mm en el segmento superior del lóbulo inferior izquierdo. Nódulo de 3 mm en el segmento basal lateral del lóbulo inferior izquierdo. Nódulo de 4 mm en el segmento basal antero medial del lóbulo inferior izquierdo, subpleural. Dos nódulos de aproximadamente 2 mm en el segmento superior del lóbulo inferior derecho. Nódulo de 4 mm en el segmento basal posterior del lóbulo inferior derecho, yuxtadiafragmático. Se revisa tomografía previa del 14 / 04 / 2009, sin apreciarse crecimiento de tamaño de estos pequeños nódulos, salvo el último del segmento basal posterior del lóbulo inferior derecho que en control previo era casi imperceptible.
Impresión diagnóstica: Control Ca gástrico. Pequeños nódulos pulmonares de naturaleza indeterminada, estables en tamaño, salvo uno del lóbulo inferior derecho que ha experimentado crecimiento. Nódulos pulmonares calcificados de aspecto residual.